INFORME DE TC DE TÓRAX
HALLAZGOS: Vía aérea principal permeable. Escasa dilatación y engrosamiento bronquial difuso bilateral, sin cambios. Atelectasias segmentarias bibasales, en el lóbulo medio y en la língula. Opacidad pseudonodular de 8 mm en el segmento superior del lóbulo inferior izquierdo (imagen 188), que en la adquisición en prono impresiona que pudiera corresponder a engrosamiento focal bronquial e impactación mucosa de la vía aérea distal, sin cambios significativos con estudio previo. No se observan imágenes de condensación. No se identifica derrame pleural. Corazón de tamaño normal. Leve cantidad líquido pericárdico, sin cambios. Grandes vasos mediastínicos de calibre normal. No se observa linfonodos mediastínicos aumentados de tamaño. Esqueleto torácico sin evidencia de lesiones infiltrativas.
IMPRESIÓN: Escasas bronquiectasias y pequeñas atelectasias subsegmentarias bilaterales, sin variaciones significativas. Mínimo derrame pericárdico, sin cambios.